Informe de TC de tórax

Descripción de hallazgos:
Tráquea y bronquios principales permeables. Bronquiectasias cilíndricas leves en el LID. No se observan focos de condensación ni nódulos sospechosos. Aumento atenuación en vidrio esmerilado en ambos lóbulos superiores parcheado, mayor en las regiones apicales, sin otros hallazgos asociados. No se identifican nódulo o focos de condensación. Atelectasias subsegmentarias bibasales, mayor en el LII. No se observa derrame pleural. Corazón de tamaño normal. Pericardio sin alteraciones. Principales vasos mediastínicos de trayecto y calibre normal. Leve aumento de calibre del tronco de la arteria pulmonar, mide 32 mm. Placas de ateroma complejas en la aorta descendente. No se observan linfonodos mediastínicos ni hiliares mayores de 10 mm. Esqueleto torácico sin lesiones óseas traumáticas ni destructivas

Impresión:
Aumento atenuación en vidrio esmerilado superior bilateral inespecífico, que podría ser de origen inflamatorio. Bronquiectasias cilíndricas basales derechas leves. Atelectasias subsegmentarias bibasales.